TOMOGRAFÍA COMPUTADA DE TÓRAX

HALLAZGOS:
Árbol tráqueo bronquial principal permeable. No observo focos de condensación ni nódulos sospechosos. Superficies pleurales y pericardio sin alteraciones. Corazón de tamaño normal. Grandes vasos mediastínicos de trayecto y calibre normales. Engrosamiento parietal concéntrico de la aorta que compromete desde la raíz hasta el arco aórtico, extendiéndose hacia la emergencia de los vasos supraórticos. Este engrosamiento compromete parcialmente la pared del tronco de la arteria pulmonar coincidiendo con un defecto de llene del lumen de la arteria pulmonar. Escasas placas de ateroma calcificadas aórticas. No se observa linfonodos mediastínicos aumentados de tamaño. Esqueleto torácico sin lesiones traumáticas ni infiltrativas evidentes.

IMPRESIÓN DIAGNÓSTICA:
Engrosamiento parietal de la aorta ascendente, que puede estar en contexto de una vasculitis. Signos sugerentes de compromiso del tronco de la arteria pulmonar por contigüidad. Mínima ateromatosis aórtica.